HALLAZGOS:
Árbol tráqueo bronquial principal permeable. No se observa imágenes de condensación. Pequeños nódulos pulmonares en el segmento basal posterior del LID de 4 mm (imagen 200), língula de 3 mm (imagen 195) y segmento basal posterior del LII de 3 mm (imágenes 263), sin cambios. El otro nódulo del segmento basal posterior del LII, ha disminuido levemente de tamaño (imagen 235), midiendo actualmente 2 mm. No han aparecido nuevos nódulos. No se identifica derrame pleural. Corazón de tamaño normal. No se observa derrame pericárdico. Grandes vasos mediastínicos de trayecto y calibre conservado. Placas de ateroma calcificadas del arco y porción descendente de la aorta. Lesión quística, de 18 x 12 mm del mediastino prevascular, compatible con un divertículo pericárdico, sin cambios. No se observa linfonodos mediastínicos aumentados de tamaño. No se observa lesiones óseas traumáticas ni destructivas. Reservorio de quimioterapia en el plano subcutáneo supraclavicular izquierdo, con extremo distal en trono venoso braquiocefálico izquierdo.

IMPRESIÓN:
Pequeños nódulos pulmonares sin cambios. Ateromatosis aórtica. Divertículo pericárdico.